TC de tórax
Hallazgos: Árbol traqueo-bronquial principal permeable. No observo nódulos pulmonares de aspecto sospechoso ni focos de condensación. Quistes aéreos subpleurales aislados en lóbulo superior derecho y lóbulo medio. Superficie pleural y pericardio sin alteraciones. Corazón de tamaño normal. Grandes vasos mediastínicos de trayecto y calibre normal. No observo adenopatías mediastínicas. Esqueleto torácico sin lesiones traumáticas ni destructivas. Nódulos tiroideos hipodensos bilaterales de hasta 10 mm. Calcificaciones puntiformes mamarias bilaterales.
Impresión: Estudio sin evidencia de diseminación torácica. Nódulos tiroideos.